TOMOGRAFÍA COMPUTADA DE TÓRAX
HALLAZGOS: Examen limitado por artefacto de movimiento respiratorio y adquisición en espiración. Árbol traqueo-bronquial principal permeable. Engrosamiento de las paredes bronquiales en língula, lóbulo medio y lóbulos inferiores. Pequeños focos de condensación periféricos adyacentes a la cisura mayor, en el segmento apicoposterior del lóbulo superior izquierdo. Pequeños nódulos completamente calcificados bilaterales, el de mayor tamaño en el segmento basal-anterior del lóbulo inferior izquierdo, benignos. Atelectasia en banda lingular. No se observa derrame pleural ni pericárdico. Corazón de tamaño normal. Grandes vasos mediastínicos de trayecto y calibre conservados. Ateromatosis parcialmente calcificada aórtica y del origen de los vasos supraaórticos, sin determinar una estenosis significativa. Ateromatosis coronaria. Calcificación del anillo mitral. Linfonodos mediastínicos aumentados de tamaño paratraqueales superiores e inferiores bilaterales, prevasculares y subaórticos de hasta 12 mm. Esqueleto torácico sin lesiones traumáticas ni infiltrativas.
IMPRESIÓN: Focos de relleno alveolar en el lóbulo superior izquierdo que podrían corresponder a cuadro inflamatorio-infeccioso. Adenopatías mediastínicas. Ateromatosis aorto-coronaria.